Informe de TC de tórax
Antecedentes clínicos de sospecha de tromboembolismo pulmonar vs infección en inmunocomprometido. Leucemia linfoblástica aguda en quimioterapia y neutropenia. Bacteremia actual por E. Coli en tratamiento. Se dispone de de tomografía computada del 23 de enero del 2019 para comparar. Hallazgos. Adecuado contraste de la arteria pulmonar y sus ramas. No se identifica defectos de llene centrales sugerentes de tromboembolismo. Arteria pulmonar de calibre normal, mide 29 mm. Corazón con dilatación del VI. Leve derrame pericárdico. No se observa dilatación de cavidades derechas. Aorta de calibre normal. Tráquea y bronquios de calibre normal, permeable. Se han agregado varios nódulos pulmonares bilaterales no cavitados de hasta 23 mm, el mayor ubicado en el segmento posterior del lóbulo superior derecho en contacto con la superficie pleural. Algunos presentan halo en vidrio esmerilado. Pequeño foco condensante lingular inferior. Aumento del engrosamiento intersticial liso pulmonar bilateral axial y periférico, asimétrico de predominio a derecha. Se ha agregado además derrame pleural bilateral moderado, sin signos de loculación y con densidad de agua. Atelectasias de los segmentos basales de los lóbulos inferiores. Catéter subclavio derecho con extremo distal en vena cava superior. No se observa adenopatías. No se identifica lesiones óseas destructivas.
Impresión: Examen sin evidencias de tromboembolismo pulmonar. Nódulos pulmonares bilaterales, que dados los antecedentes, pueden corresponder a infección fúngica angioinvasiva. Significativo aumento del compromiso intersticial pulmonar bilateral, compatible con edema pulmonar. Moderado derrame pleural bilateral. Dilatación de cavidades cardíacas izquierdas.